TOMOGRAFÍA COMPUTADA DE TÓRAX

HALLAZGOS:
No se observan defectos de llene en el árbol arterial pulmonar compatible con trombos. El tronco de la arteria pulmonar mide 21 mm. de diámetro. Cámaras cardíacas de tamaño conservado con una relación ventrículo derecho - ventrículo izquierdo menor de 1. Grandes vasos mediastínicos sin alteraciones. No se observan linfonodos mediastínicos aumentados de tamaño. Superficies pleurales y pericardio sin alteraciones. Árbol tráqueo bronquial principal permeable. Pulmones sin imágenes de condensación. Se observan nódulos de 4.5 mm. en el segmento apical del lóbulo superior derecho (imagen 53) y uno de menos de 4 mm. calcificado en el segmento lateral del lóbulo medio (imagen 149). Enfisema centrolobulillar mayor en los lóbulos superiores. Bandas atelectásicas subsegmentarias basales derechas. Esqueleto torácico sin lesiones traumáticas ni infiltrativas evidentes.

IMPRESIÓN DIAGNÓSTICA:
Examen sin evidencias de tromboembolismo pulmonar. Enfisema pulmonar. Nódulos pulmonares de aspecto inespecífico. Bandas atelectásicas basales derechas.